Tomografía computada de tórax

Hallazgos:
Tráquea y bronquios principales permeables. Cambios postquirúrgicos de lobectomía inferior derecha, con expansión pulmonar bilateral compensatoria. Grandes vasos permeables y de calibre conservado. Placa de ateroma calcificado en arco aórtico. Bandas atelectásicas de aspecto cicatricial asociado a bronquiectasias por tracción en segmentos posteriores de lóbulo superior derecho. Quiste pulmonar subpleural de 22 mm. en relación a segmento posterior del lóbulo superior derecho. No se observan signos de derrame pleural ni neumotórax. No se observan nódulos ni condensaciones. Corazón de tamaño conservado. No se observan linfonodos mediastínicos mayores a 10 mm.

Impresión:
Cambios postquirúrgicos de lobectomía inferior derecha. Atelectasia de aspecto cicatricial en segmento posterior de lóbulo superior derecho.